TOMOGRAFÍA COMPUTADA DE TÓRAX
DESCRIPCIÓN DE HALLAZGOS: El árbol tráqueo bronquial principal se observa permeable. No se identifica focos de condensación ni neumotórax en forma bilateral. Fenómenos hipoventilatorios en base pulmonar izquierda. Corazón de tamaño normal. No observo derrame pericárdico ni derrame pleural. Aorta de calibre conservado. Linfonodos mediastínicos aumentados de tamaño, miden hasta 12 mm. No se observa lesiones óseas traumáticas.
IMPRESIÓN: Adenopatías mediastínicas, inespecíficas.